TC DE TÓRAX
HALLAZGOS: Adecuado contraste de la arteria pulmonar y sus ramas, no se observaron defectos de llenado que sugieran trombos. Tronco de la arteria pulmonar de calibre normal. Cámaras cardíacas de tamaño normal. Moderado derrame pericárdico. Pequeñas calcificaciones en arterias coronarias. Aorta torácica permeable y de calibre normal, con algunas placas de ateroma parietales parcialmente calcificadas. Troncos supraaórticos elongados. Derrame pleural leve derecho y moderado izquierdo, mayor que en estudio previo. No se observaron adenopatías. Vía aérea principal permeable. Condensación - atelectasia parcial del lóbulo inferior izquierdo. Bandas atelectásicas en el lóbulo inferior derecho, de menor cuantía que en examen anterior. No se observa lesiones óseas de carácter agresivo. Pequeña hernia hiatal por deslizamiento.
IMPRESIÓN: Sin evidencias de tromboembolismo pulmonar. Derrame pleural bilateral mayor a derecha, mayor que en examen previo. Moderado derrame pericárdico. Condensación - atelectasia del lóbulo inferior izquierdo. Ateromatosis aortocoronaria.